TOMOGRAFÍA COMPUTADA DE TÓRAX
HALLAZGOS: Árbol traqueo bronquial principal permeable, con algunas calcificaciones parietales de los bronquios segmentarios y subsegmentarios. Nódulos centrolobulillares con distribución en árbol en brote, en los segmentos anteriores y posteriores del lóbulo superior derecho, lóbulo medio y en segmentos inferiores de la língula, compatibles con enfermedad de la vía aérea pequeña. Persiste escaso relleno alveolar en los segmentos anterior del LSD y lingular inferior, de menor extensión con respecto a examen previo. Bandas densas basales izquierdas de aspecto atelectásico. Adenopatía paratraqueal derecha de 10 mm, de menor tamaño con respecto a examen previo. La adenopatía subcarinal previamente descrita ha disminuido de tamaño. Linfonodo pericárdico derecho, estable. Grandes vasos mediastínicos de tamaño normal. Aorta ascendente mide 35 mm y el tronco de la arteria pulmonar 28 mm. Placas de ateroma calcificadas aórticas, tronco supraaórticos y arterias coronarios. Corazón aumentado de tamaño. No se observa derrame pericárdico. No se observa el lóbulo tiroideo izquierdo. Esqueleto óseo torácico sin lesiones.
IMPRESIÓN DIAGNÓSTICA: Control de bronquiolitis respiratoria de probable origen infeccioso, con disminución de su extensión y resolución casi completa de los focos de condensación antes descritos. Cardiomegalia. Ateromatosis cálcica aórtica y coronaria.